TC de tórax

Descripción de hallazgos:
Contraste subóptimo de la arteria pulmonar y sus ramas, en estas condiciones se observa defecto de llenado central hipodenso en la rama derecha de la arteria pulmonar, que se extiende a las ramas para el lóbulo superior e interlobar, compatible con trombo, también hay compromiso de ramas segmentarias en dichos lóbulos, anterior y apicoposterior del lóbulo superior izquierdo, subsegmentarias del lóbulo medio y de la rama para el segmento basal anteromedial del lóbulo inferior izquierdo. El tronco arteria pulmonar dilatado, mide 35 mm, ya presente en estudio anterior. Corazón de tamaño normal, no se observa derrame pericárdico. Aorta torácica permeable y de calibre conservado, presenta placas de ateroma predominantemente no calcificadas parietales, así como los troncos supraaórticos, con estenosis mayor del 50% en la arteria subclavia izquierda proximal. No se observa derrame pleural ni neumotórax. Adenopatía paratraqueal inferior derecha de 15 mm. Sonda enteral avanzada a estómago. Catéteres centrales derechos en vena cava superior. Vía aérea principal permeable. Tubo traqueal a de la carina. Secreciones en el bronquio intermediario y bronquio lingular. Focos de condensación mal delimitados que comprometen casi la totalidad del lóbulo inferior derecho, los segmentos basales del lóbulo inferior izquierdo y la língula, que han aumentado significativamente respecto a examen previo. Prácticamente se ha resuelto el vidrio esmerilado difuso bilateral y el foco de condensación periférico del lóbulo medio. Resto del examen sin nuevos hallazgos que consignar.

Impresión:
Tromboembolismo pulmonar de rama derecha, con compromiso de ramas lobares y segmentarias bilaterales, sin signos de sobrecarga ventricular derecha. Extensos focos de condensación en lóbulos inferiores y língula. Resolución del vidrio esmerilado difuso bilateral.